Tomografía computada de tórax

Hallazgos:
Árbol traqueo-bronquial principal permeable. No se observan focos de condensación. No se observa cambios en el nódulo sólido del segmento lateral del lóbulo medio (imagen 173), mide 5 mm. No han aparecido nuevos nódulos. Corazón de tamaño normal. Pleura y pericardio sin alteraciones. Grandes vasos mediastínicos de trayecto y calibre conservado. Ateromatosis aórtica. En imágenes del cuello se observa Linfonodo inespecífico en la región yugular baja izquierda de 10 mm, sin cambios respecto a estudio previo. No se observa linfonodos mediastínicos aumentados de tamaño. No se observan lesiones óseas traumáticas ni destructivas en el esqueleto óseo torácico.

Impresión:
Nódulo pulmonar en el lóbulo medio, sin cambios respecto a estudio previo.